Tomografía computada de tórax
Hallazgos: Aorta de calibre normal, sin evidencias de disección. Porciones visibles de la aorta abdominal de calibre normal, permeable, así como sus ramas principales. Los vasos supraaórticos de configuración habitual, permeables. Arteria pulmonar de calibre normal. Tráquea y bronquios principales de calibre conservado, permeables. No observo linfonodos mediastínicos aumentados de tamaño. Los campos pulmonares se observan bien expandidos, con algunas tenues lineales bibasales, probablemente en el contexto de escasa ventilación. No observo imágenes sugerentes de condensación. No observo signos de neumotórax ni derrame pleural.
Impresión: Examen sin evidencias de disección aortica.